Tomografía computada de tórax

Descripción de hallazgos:
Aorta ascendente protésica y descendente de calibre normal. No se observan dilataciones patológicas o extravasación de mdeio de contraste. Las medidas son: Segmento Medida (mm) Anillo valvular aórtico 22 Porción sinusal 33 Unión sino-tubular 26 Aorta ascendente proximal 30 Aorta ascendente distal 30 Arco aórtico transverso 27 Arco aórtico distal 27 Istmo 27 Aorta descendente 26 Troncos supraaórticos permeables y calibre conservado. Tronco de la arteria pulmonar de 25 mm de diámetro. Material de sutura y calcificaciones en el mediastino superior. Corazón de tamaño normal. Pericardio sin alteraciones. Electrodo de estimulación epicárdica abandonado. No se observan linfonodos mediastínicos aumentados de tamaño. Algunos calcificados. Superficie pleural sin alteraciones. Árbol traqueobronquial principal permeable. No se observan nódulos sospechosos ni imágenes de condensación. Alambres de cerclaje esternal bien posicionados, sin alteraciones. Esqueleto toráxico sin lesiones destructivas evidentes. Elemento metálico de 10 mm en las partes blandas lateral a la clavícula derecha. Quistes pancreáticos y renal izquierdo.

Impresión:
Control de cirugía aórtica sin evidencia de complicaciones.